Hallazgos: Árbol traqueo-bronquial principal permeable. Engrosamiento paredes bronquiales de mayor predominio en segmentos basales, língula y LM. Múltiples focos parcheados de condensación, con distribución peribroncovascular y subpleural. Algunas condensaciones presentan cavitaciones, que han disminuido de tamaño, dentro de ellas destaca las condensaciones del LM (Imagen 129 y 136), donde cavitación actual mide 7 mm (antes 18 mm). También las localizadas en la língula (imagen 150, imagen 125) y en bases pulmonares (imagen 159), muestran disminución de tamaño de cavitación y en forma leve de la condensación. La opacidad nodular del segmento apical del LSD (imagen 74), ha tendido a cavitar. Mientras que el resto de las cavitaciones presentan discreta disminución de tamaño. Ha aparecido un tenue vidrio esmerilado en el lóbulo superior derecho distribución central. Persiste el engrosamiento pleural no focal, sin cambios significativos. No se observa derrame pleural. Pericardio fino. Corazón de tamaño normal. Grandes vasos mediastínicos de calibre y trayecto normales. Ateromatosis cálcica aortocoronaria. No se observa linfonodos mediastínicos mayores de 10 mm de tamaño. Fracturas costales derechas con signos de consolidación y acuñamiento cuerpo vertebral de T7, sin cambios. Bocio difuso.
Impresión diagnóstica: Leve disminución de los focos de condensación y cavitaciones al comparar con estudio previo. Ateromatosis cálcica aortocoronaria. Bocio difuso.